INFORME DE TC DE TÓRAX

HALLAZGOS:
Vía aérea principal permeable. No se observa focos de condensación. Nódulo pulmonar sólido triangular paracisural de 10 mm en el segmento superior del lóbulo inferior derecho. No se observa derrame pleural. Grandes vasos mediastínicos de trayecto y calibre conservados, con algunas placas de ateroma parietales calcificadas aórticas. Corazón de tamaño normal. Calcificaciones en arterias coronarias. Linfonodos mediastínicos de tamaño normal.

IMPRESIÓN:
Nódulo pulmonar derecho de naturaleza indeterminada, pudiera corresponder a linfonodo intrapulmonar. Ateromatosis cálcica aorto-coronaria.